TC de tórax

Descripción de hallazgos:
Vía aérea central permeable. Pulmones hipo insuflados, no se observan focos de condensación ni nódulos sospechosos. Bandas atelectásicas bibasales. Superficies pleurales sin alteraciones. Corazón de tamaño normal. No se observa derrame pericárdico. Calcificaciones coronarias y en el anillo valvular mitral. Grandes vasos mediastínicos de calibre normal. Origen común de arteria carótida común izquierda y tronco braquiocefálico derecho como variante anatómica. Placas de ateroma mixtas en arco aórtico, aorta descendente y troncos supraaórticos. No se observa adenopatías mediastínicas, hiliares ni axilares. No se observa lesiones óseas destructivas.

Impresión diagnóstica:
Ateromatosis aortocoronaria y de troncos supraaórticos. Calcificación del anillo valvular mitral.